Informe de TC de tórax
Descripción de hallazgos: Árbol traqueo-bronquial permeable. Sin imágenes de condensación ni nódulos sospechosos. Superficies pleurales y pericardio sin alteraciones. Corazón de tamaño normal. Grandes vasos mediastínicos de trayecto y calibre normales. No se observan linfonodos mediastínicos aumentados de tamaño. Esqueleto torácico sin lesiones traumáticas ni infiltrativas evidentes.
Impresión: Sin evidencia de diseminación torácica.